Hallazgos:
Adecuado contraste de la arteria pulmonar y sus ramas. No se observan defectos de llenado compatibles con trombos. Tronco de la arteria pulmonar de calibre normal. Corazón de tamaño normal. Aorta permeable y de calibre en el límite superior de la normalidad en su porción ascendente, mide 39 mm. Algunas placas calcificadas de arco y aorta descendente. Superficies pleurales y pericardio sin alteraciones. Árbol traqueo bronquial principal permeable. Bandas atelectásicas subsegmentarias y leve dilatación bronquial cilíndrica basal izquierda. Tenue vidrio esmerilado en zonas de declive sugerentes de fenómenos hipoventilatorios. No se observan linfonodos mayores a 10 mm. Lesiones hipodensas hepáticas (3) de hasta 13 mm. Esqueleto torácico sin lesiones de aspecto agresivo.

Impresión diagnóstica:
Examen sin evidencia de tromboembolismo pulmonar. Leve ateromatosis calcificada aortica.